Descripción de hallazgos: Vía aérea principal permeable. No se identifica focos de condensación ni nódulos sospechosos. No se identifica derrame pleural ni neumotórax. Leve enfisema pulmonar paraseptal. Aumento de tamaño de las cámaras cardiacas izquierdas. No se identifica derrame pericárdico. Extensas calcificaciones de las arterias coronarias. Calcificaciones en los velos de la válvula aórtica. Dilatación de la raíz aórtica, la región sinusal mide 47 x 43 mm, unión sinotubular 41 mm y aorta ascendente de calibre aumentado, mide 43 mm de diámetro. Finas calcificaciones parietales en arco aórtico y aorta descendente. No se observa placas ateromatosas en la porción ascendente tubular. Tronco de la arteria pulmonar de 32 mm. No se identifica adenopatías mediastínicas. No se identifica lesiones óseas destructivas en el esqueleto torácico. Espondilosis dorsal. Fractura no desplazada con signos de consolidación en evolución del sexto arco costal anterior derecho. Estrecho contacto entre la tabla interna del esternón y el pericardio anterior del ventrículo derecho. Clips metálicos en lecho vesicular. Al menos tres lesiones hipodensas hepáticas, dos en lóbulo derecho y una en el izquierdo, de hasta 25 mm, de aspecto quístico.
Impresión: Dilatación de la raíz aórtica y de aorta ascendente. Ateromatosis aórtica y coronaria. Leve enfisema pulmonar. Dilatación del tronco de la arteria pulmonar. Fractura costal derecha no desplazada.